TC de tórax
Hallazgos: Arbol tráqueo bronquial principal permeable. Engrosamiento difuso de las paredes bronquiales bilateral con algunas imágenes endoluminales sugerente de secreciones. Bronquiectasias cilíndricas y quísticas en el lóbulo inferior derecho. Pequeños nódulos calcificados y calcificación endobronquial basal lateral en dicho lóbulo. No se observan focos de condensación. Algunos nódulos pulmonares bilaterales menores de 4 mm. Opacidad pulmonar focal alargada de 9 mm en el segmento superior del lóbulo inferior derecho. Algunos micronódulos centrolobulillares en la periferia de los lóbulos superiores, posiblemente en relación con hábito tabáquico. Enfisema centrolobulillar y paraseptal en los lóbulos inferiores, más acentuado a derecha. Imagen quística de 17 mm en el lóbulo superior derecho. No se observa derrame pleural. Calcificación pleural de 13 mm basal posterior en el LID, inespecífica. Dilatación de la aorta ascendente hasta 40 mm y dilatación sacular focal en el aspecto lateral del arco aórtico de aproximadamente 7 x 17 mm, con placa de ateroma parcialmente calcificada en su lumen. Tronco de la arteria pulmonar de calibre normal. Prótesis en vena cava superior desde la confluencia yugulosubclavia derecha. Cavidades cardíacas de tamaño normal. Leve derrame pericárdico. Ateromatosis aórtica, de troncos supraaórticos y coronaria parcialmente calcificada. Linfonodos mediastínicos de tamaño normal, uno paraesofágico derecho calcificado. Algunos linfonodos axilares derechos levemente aumentados de tamaño, asociados a aumento de densidad del tejido adiposo circundante, sin colecciones. Nódulo suprarrenal izquierdo de 26 mm, con contenido adiposo, que pudiera corresponder a mielolipoma.
Impresión diagnóstica: Bronquiectasias en lóbulo inferior derecho y signos de enfermedad de la vía aérea. Pequeños nódulos pulmonares bilaterales de naturaleza indeterminada. Enfisema pulmonar. Leve derrame pericárdico. Dilatación de aorta ascendente y focal del arco aórtico. Ateromatosis calcica aorto-coronaria y de troncos supraaórticos. Linfonodos axilares derechos levemente aumentados de tamaño asociados a cambios de aspecto inflamatorio circundantes.